INFORME DE TC DE TÓRAX

ANTECEDENTES CLÍNICOS:
Tumor de las células de la granulosa del ovario izquierdo en control. Se compara con tomografía de septiembre de 2017.

HALLAZGOS:
Tráquea y bronquios permeables. No se observan focos de condensación. Persiste una aumento atenuación en vidrio esmerilado en la base hemitórax derecho sin cambios. El nódulo del lóbulo superior izquierdo no presenta variaciones de morfología y tamaño, mide 16 mm. En nódulo del lóbulo superior derecho que medía de 6 mm actualmente mide 2- 3 mm (imagen 108) y el nódulo basal medial derecho que medía 12 mm, mide 7 mm (imagen 262). No han aparecido otros nódulos. No se observa derrame pleural. Aorta torácica y arteria pulmonar de calibre conservado. Corazón de tamaño normal. No se observan adenopatías mediastínicas. Adenopatía hiliar derecha sin cambios. Estructura ósea sin lesiones destructivas o infiltrativas. Ganglio cervical inferior izquierdo levemente aumentado de tamaño, sin variaciones.

IMPRESIÓN:
Disminución del tamaño de los dos nódulos pulmonares derechos descritos en el examen anterior. El nódulo pulmonar apical izquierdo sin cambios. Adenopatía hiliar derecha y cervical inferior izquierda sin variaciones.